Tomografía computada de tórax

Descripción de hallazgos:
Vía aérea principal permeable. Leve engrosamiento difuso de las paredes bronquiales. No se observa condensaciones ni nódulos sospechosos. No se observa derrame pleural. Grandes vasos mediastínicos de calibre normal. Calcificaciones parietales en la raíz aórtica, en el arco y la aorta descendente. No se observa placas ateromatosas calcificadas en la aorta ascendente. Corazón de tamaño conservado. Extensas calcificaciones en arterias coronarias, no se observa derrame pericárdico. Linfonodos mediastínicos de tamaño normal. No se observa lesiones óseas destructivas.

Impresión:
Ateromatosis aortocoronaria.